Hallazgos:
Con el examen se confirma una fractura del arco posterior de la undécima costilla derecha, no desplazada, asociada a aumento de partes blandas con aspecto de un hematoma subperióstico. No se observa derrame pleural. No se observa neumotórax. La tráquea y los bronquios principales se encuentran permeables. En el parénquima pulmonar se observa un nódulo no calcificado de 5 mm en el segmento basal posterior del lóbulo inferior derecho. Corazón y grandes vasos mediastínicos de calibre normal. No observo alteraciones pericárdicas.

Impresión diagnóstica:
Fractura reciente de arco costal posterior de la undécima costilla derecha. Pequeño nódulo pulmonar de aspecto indeterminado en el lóbulo inferior derecho, se sugiere su control con tomografía computada no contrastada en 6 meses.